INFORME DE TC DE TÓRAX
DESCRIPCIÓN DE HALLAZGOS: Tubo endotraqueal en posición adecuada. Ambos catéteres yugulares con su extremo distal en vena cava superior. Pequeño defecto de llene en relación al punto de entrada del catéter yugular derecho con aspecto de trombo. Derrame pleural bilateral de moderada cuantía con condensación de los lóbulos inferiores, posiblemente por atelectasia pasiva. Tráquea y bronquios principales permeables. Focos de atenuación en vidrio esmerilado en el LS y LM posiblemente origen inflamatorio infeccioso. Corazón de tamaño normal. Derrame pericárdico de moderada cuantía. No se observan linfonodos mediastínicos aumentados de tamaño.